TC DE TÓRAX
HALLAZGOS: Examen técnicamente adecuado, con buena opacificación de la arteria pulmonar y sus ramas. No se observan defectos de llene en el árbol arterial pulmonar compatibles con trombos. Tronco de la arteria pulmonar de 20 mm de diámetro. Cámaras cardiacas de tamaño conservado, con relación VD/VI < 1. Aorta de calibre normal. No se observan linfonodos mediastínicos aumentados de tamaño. Linfonodos supraclaviculares izquierdos de hasta 7 mm, sin cambios. Superficies pleurales y pericardio sin alteraciones. Árbol traqueo-bronquial principal permeable. Pulmones sin imágenes de condensación ni nódulos sospechosos. Atelectasias segmentarias bibasales. Reservorio de quimioterapia en pared torácica izquierda, con el extremo de catéter situado en vena cava superior. Esqueleto torácico sin lesiones destructivas.
IMPRESIÓN: Examen sin evidencias de tromboembolismo pulmonar.